Informe de TC de tórax

Descripción de hallazgos:
Tráquea y bronquios permeables. Leve enfisema paraseptal bilateral sin cambios significativos. Opacidad de bordes irregulares con calcificaciones internas en LSD, sin cambios respecto a estudio previo. Caudal a esta se identifica un nódulo de aspecto de linfonodo intrapulmonar con algunas calcificaciones ya descrito, de 4 mm (Imagen 95) en segmento posterior del LSD, sin cambios. Se aprecia también calcificaciones en linfonodos hiliares derechos y subcarinal. Se ha resuelto la opacidad nodular con tenue vidrio esmerilado adyacente en segmento superior del LII. No han aparecido nuevos nódulos sospechosos. Corazón de tamaño normal. Grandes vasos mediastínicos de trayecto y calibre normales. Como variante anatómica la arteria vertebral izquierda se origina del arco aórtico. No se observan linfonodos mediastínicos aumentados de tamaño. Nódulo solido en mediastino anterior de 10 mm, sin cambios. Esqueleto torácico sin lesiones traumáticas ni infiltrativas evidentes. Espondilosis dorsal.

Impresión:
Sin evidencia de diseminación torácica. Resolución de la opacidad del lóbulo inferior izquierdo. Opacidad apical derecha de aspecto cicatricial, con calcificaciones asociado a múltiples ganglios hiliares y mediastínicos parcialmente calcificados, lo que sugiere secuelas de tuberculosis. Enfisema paraseptal leve. Pequeño linfonodo en mediastino anterior, sin cambios.